TC de tórax

Descripción de hallazgos:
Tráquea permeable. Desviación de estructuras mediastínicas hacia la izquierda, secundario a neumoctomía. Espacio por neumoctomía izquierda de pared engrosada en forma difusa, sin cambios. Enfisema centrolobulillar y en menor medida paraseptal moderado a derecha, sin cambios. Banda atelectásica subsegmentaria basal derecha. Corazón de tamaño normal. No se observa derrame pericárdico. Grandes vasos mediastínicos de calibre normal. Ateromatosis aórtica. No se observa derrame pericárdico. No se identifican linfonodos mediastínicos aumentados de tamaño. No se observa lesiones óseas traumáticas ni destructivas. Foco de enostosis en cuerpo vertebral de T11. Catéter reservorio de quimioterapia, con su extremo distal en vena cava inferior. Fractura costal del arco anterior de la séptima costilla.

Impresión:
Control de neoplasia pulmonar con neumoctomía izquierda sin cambios significativos respecto a estudio previo. Enfisema pulmonar moderado a derecha.